TC de tórax

Hallazgos:
Ha aumentado el engrosamiento pleural concéntrico izquierdo de aspecto neoplásico, lo que es particularmente notorio en el plano de la cisura mayor. También se observa aumento del engrosamiento intersticial peribroncovascular en el lóbulo inferior izquierdo. Persiste la imagen sugerente de invasión de la vena pulmonar superior izquierdo. Corazón de tamaño normal. Discreto engrosamiento pericárdico en el lado izquierdo, con pérdida del plano de clivaje con el engrosamiento pleural. Nódulo mediastínico anterior de 22 mmm con pequeñas calcificaciones en su espesor, sin cambios Pulmón derecho sin alteraciones. Tráquea y bronquios principales permeables.

Impresión:
Aumento del engrosamiento pleural izquierdo de aspecto neoplásico, Discreto aumento de tamaño del nódulos mediastínico anterior.